HALLAZGOS:
Árbol traqueo-bronquial principal permeable. Se ha retirado tubo endotraqueal. Focos de condensación basales posteriores bilaterales. Remisión de foco de condensación en el lóbulo superior derecho Atelectasias pasivas bibasales. Leve derrame pleural bilateral, no se aprecia neumotórax. Se ha instalado sonda enteral avanzada hacia abdomen No se observa linfonodos mediastínicos aumentados de tamaño. Corazón de tamaño normal, pericardio fino. Grandes vasos mediastínicos de trayecto y calibre normal. Resto del examen sin cambios significativos.

IMPRESIÓN:
Atelectasia y condensación basal posterior bilaterales Leve derrame pleural bilateral. Resto sin cambios significativos.